HALLAZGOS:
Vía aérea principal permeable. No se observa focos de condensación. El nódulo del segmento superior del LII (imagen 52) ha aumentado levemente de tamaño y de densidad, mide 7 mm (medía 6 mm). No se observa otros nódulos pulmonares sospechosos. No se observa derrame pleural. Grandes vasos mediastínicos permeables y de calibre conservado. Corazón de tamaño normal. Catéter reservorio subcutáneo pectoral derecho con extremo distal en aurícula derecha. No se observa adenopatías mediastínicas. Esqueleto torácico sin lesiones destructivas.

IMPRESIÓN:
Nódulo pulmonar izquierdo de leve mayor tamaño.